Hallazgos:
Árbol traqueo-bronquial principal permeable. No se observa imágenes de condensación ni nódulos pulmonares mayores de 5 mm. Pequeños nódulos endobronquiales derechos, con aspecto de impactaciones mucosas. Dos neumatoceles subpleurales apicales izquierdos de hasta 21 mm. Opacidad alargada en vidrio esmerilado en el segmento apicoposterior de lóbulo superior izquierdo subpleural. Atelectasias bibasales. Superficies pleurales y pericardio sin alteraciones. No se observa neumotórax. Corazón de tamaño normal. Grandes vasos mediastínicos de trayecto y calibre normales. No se observa linfonodos mediastínicos aumentados de tamaño. Fractura cabalgada del aspecto anterior del primer arco costal izquierdo. Aumento de volumen de la musculatura cervical lateral izquierda, posiblemente por edema.

Impresión:
Fractura cabalgada del primer arco costal izquierdo, según lo descrito. Neumatoceles apicales y opacidad en vidrio esmerilado apicoposterior en el lóbulo superior izquierdo, posiblemente post traumáticos.